Hallazgos:
Cánula de traqueostomía bien posicionada, con algunas secreciones en la tráquea. Vía aérea principal permeable. Atelectasia total de los lóbulos inferiores, parcial de la lingula y del segmento posterior del lóbulo superior derecho, con bronquios permeables. Persisten las opacidades en vidrio esmerilado en ambos lóbulos superiores, con aumento de los nódulos centrolobulillares confluentes, con mayor compromiso y extensión en el lóbulo medio y língular que en examen previo, posiblemente de origen inflamatorio - Infeccioso. Engrosamiento septal liso bilateral, de aspecto congestivo, más evidente que en estudio previo. Aumento del derrame pleural bilateral, mayor a derecha, actualmente de moderada cuantía, sin signos de encapsulamiento. Corazón aumentado de tamaño, crecimiento de aurícula izquierda. no observo derrame ni calcificación del pericardio. Dilatación de la arteria pulmonar, similar que en estudio previo. Resto de los grandes vasos mediastínicos de calibre conservados Linfonodos mediastínicos sin cambios. Vía venosa por acceso periférico la extremidad superior derecha con extremo distal en la aurícula derecha. Resto del estudio sin variaciones significativas.

Impresión:
Signos de edema pulmonar, mayores respecto a estudio previo. Cardiomegalia, signos de hipertensión pulmonar. Derrame pleural bilateral, que ha aumentado. Resto sin variaciones significativas.